TC de tórax
Descripción de hallazgos: Árbol tráqueo-bronquial principal permeable. Grandes vasos mediastínicos de trayecto y calibre normal. Placas ateromatosas calcificadas en las paredes aórticas. Pulmones bien insuflados, sin imágenes de condensación. Nódulo sólido de 9 mm en el segmento apical del lóbulo superior derecho, nódulo sólido de 9 mm de diámetro en el segmento apical del lóbulo inferior izquierdo. Opacidad focal de distribución peribronquiolar en el segmento apicoposterior. Pequeños nódulos sub pleurales que posiblemente corresponden a linfonodos intrapulmonares. No se observa derrame pleural. No se observa linfonodos mediastínicos aumentados de tamaño. Corazón de tamaño normal.
Impresión diagnóstica: 1. Sin evidencias de neumoconiosis. 2. Nodulos solidos en ambos lobulos superiores de naturaleza indeterminada. 3. Ateromatosis calcica aortica.